Tomografía computada de tórax
Hallazgos: No se observan defectos de llene en el árbol arterial pulmonar compatibles con trombos. Tronco de la arteria pulmonar de 28 mm de diámetro. Cámaras cardiacas de tamaño conservado, con relación VD/VI < 1. Grandes vasos mediastínicos de calibre normal. Placas ateromatosas calcificadas aórticas y de troncos supraaórticos. Lesión paratraqueal ovalada, bien delimitada, con densidad en rango líquido, de 30 mm, sin cambios. No se observan linfonodos mediastínicos aumentados de tamaño, con algunos pequeños ganglios calcificados paratraqueales y en el hilio pulmonar derecho. Pericardio sin alteraciones Derrame pleural izquierdo laminar y derecho leve sin cambios significativos. Árbol traqueo-bronquial principal permeable con escasas secreciones mucosas en la tráquea. Engrosamiento de paredes bronquiales. Leve enfisema centrolobulillar en lóbulos superiores. No se observan imágenes de condensación ni nódulos sospechosos. Atelectasia parcial de segmento basal posterior y lateral del lóbulo inferior derecho y subsegmentaria del lóbulo inferior izquierdo. Esqueleto torácico sin lesiones traumáticas ni infiltrativas evidentes.
Impresión diagnóstica: Examen sin evidencias de tromboembolismo pulmonar. Leve derrame pleural sin cambios significativos. Opacidades pulmonares de aspecto atelectásico bibasales. Lesión mediastínica de aspecto quístico, no agresiva, sin cambios. Ateromatosis aórtica.